INFORME DE TC DE TÓRAX
HALLAZGOS: Vía aérea principal permeable. Defecto en la pared anterior de la tráquea proximal, que impresiona secundario a traqueostomía. No se observan focos de condensación. Nódulo ovalado de 6 mm en relación a cisura menor, sugerente de linfonodo (imagen 84). Pequeña imagen quística de 5 mm en segmento basal posterior del LID, inespecífica. Pleura y pericardio normales. Corazón de tamaño normal. Dilatación y contenido hipodenso en el lumen de la carótida común derecha, que determina severa disminución de calibre del vaso, con paso filiforme del medio de contraste. Se identifica un engrosamiento parietal hipodenso en el origen del vaso, asociado a discreto aumento de densidad del tejido adiposo circundante. Dicho vaso también presenta calcificaciones parietales en la periferia. Linfonodos mediastínicos e hiliares de tamaño y aspecto normal. Linfonodo infratiroideo derecho redondeado de 7 mm. Aspecto heterogéneo de LTD, con calcificaciones puntiformes. Esqueleto torácico sin lesiones traumáticas ni infiltrativas evidentes.
IMPRESIÓN DIAGNÓSTICA: Sin evidencia de diseminación secundaria torácica. Signos de trombosis de ACI derecha. Adenopatía cervical inferior derecha.